TC de tórax

Descripción de hallazgos:
No se observan defectos de llene en el árbol arterial pulmonar compatibles con trombos. Tronco de la arteria pulmonar de 32 mm de diámetro. Cardiomegalia a expensas principalmente de crecimiento de aurícula derecha aumentada de tamaño, relación VD/VI < 1. Aorta elongada, con placas ateromatosas. Adenopatías paratraqueales inferiores derechas y subcarinales de hasta 16mm. Derrame pericárdico leve. Tráquea y bronquios principales permeables. Tubo traqueal a 25mm de la carina. Condensación casi completa del LII y de parte de los segmentos basales del LID. Engrosamento septal periférico del LSD, asociado a vidrio esmerilado parcheado. Neumotórax izquierdo moderado, con un tubo de drenaje ingresando por el flanco izquierdo. Fracturas del tercer al séptimo arco costal anterior izquierdo y del segundo a séptimo arco costal anterior derechos. Acuñamiento anterior de L1. Enfisema de partes blandas en la pared toráxica izquierda. Bocio tiroídeo multinodular con un componente intratoráxico izquierdo y desplazamiento de la tráquea hacia contralateral. Vesícula en porcelana. Enfermeda ateromatosa difusa con defectos de llene en las arterias esplénica y renal izquierda compatibles con trombos. Áreas en cuña de menor realce en el riñón izquierdo y posiblemente tercio medio renal derecho compatibles con infartos renales. Cicatrices renales corticales bilaterales

Impresión:
Examen sin evidencias de tromboembolismo pulmonar. Condensación casi completa del LII y de parte de los segmentos basales del LID, y signos de edema intersticial. Neumotórax izquierdo moderado. Cardiomegalia a expensas de crecimiento de aurícula derecha y signos de hipertensión pulmonar. Leve derrame pericárdico. Adenopatías mediastínicas, inespecíficas. . Enfermedad ateromatosa difusa con signos de trombosis de arteria esplénica y renal izquierda, asociado a infartos segmentarios renales bilaterales, mayor a izquierda. Se sugiere evaluar dirigidamente. Fracturas costales bilaterales y acuñamiento anterior de L1.